TOMOGRAFÍA COMPUTADA DE TÓRAX
DESCRIPCIÓN DE HALLAZGOS: Árbol traqueo-bronquial principal permeable. Pulmones adecuadamente insuflados, sin imágenes de condensación ni nódulos mayores de 4 mm. Superficies pleurales y pericardio sin alteraciones. Corazón de tamaño normal. Aorta de calibre normal. Arteria pulmonar mide 33 mm en su tronco. No se observa adenopatías mediastínicas ni hiliares. Esófago cervical en su porción distal visible de aspecto edematoso. Prótesis metálica de 12 cm de extensión en el esófago torácico, aproximadamente a 86 mm de la unión gastroesofágica, permeable y amplia. No se observa colecciones adyacentes ni gas extraluminal. Se aprecia contraste oral en estómago, sin evidencia de fugas al mediastino. Esqueleto torácico sin lesiones traumáticas ni infiltrativas evidentes. Quistes renales bilaterales.
IMPRESIÓN: Prótesis esofágica normosituada, sin evidencia de complicación mediastínica. Leve dilatación de la arteria pulmonar.